TC de tórax
Hallazgos: Estudio realizado sin medio de contraste endovenoso. Tráquea permeable. Extensa masa pulmonar derecha que compromete todo el lóbulo superior y parte del lóbulo medio, se extiende al hilio, infiltrando el lumen del bronquio fuente a través del bronquio lobar superior, contacta y comprime el tercio medio de la vena cava superior. Tampoco se observa un plano de clivaje adiposo con el tercio medio del esófago ni con la pared lateral derecha de la tráquea distal. Además esta masa en su aspecto superior oblitera el tejido adiposo extrapleural, se extiende a la pared torácica, contactando el plano muscular profundo y determinando erosión de la cortical interna de los arcos costales superiores y medios. Leve enfisema pulmonar paraseptal. Opacidades reticulares subpleurales pulmonares bilaterales, mayores a izquierda, asociadas a engrosamiento septal, algunas bronquiolectasias por tracción y vidrio esmerilado, sin panalización. Leve derrame pleural derecho. Dilatación de la arteria pulmonar, mide 31 mm. Extensas calcificaciones parietales aórticas y en troncos supraaórticos. Tiroides aumentada de tamaño. Corazón de tamaño normal, no se observa derrame pericárdico. Calcificaciones extensas en arterias coronarias. Adenopatías paratraqueales superiores e inferiores derechas y prevasculares derechas de hasta 16 mm en el eje menor. Dilatación de la vía biliar extrahepática hasta 10 mm en el colédoco. Lesión hipodensa de aspecto quístico en el cuerpo pancreático de 9 mm.
Impresión: Gran masa pulmonar derecha con extensión hiliar, bronquial y a la pared torácica, según lo descrito, de aspecto neoplásico. Adenopatías mediastínicas derechas. Leve derrame pleural derecho. Enfisema pulmonar y signos de enfermedad pulmonar intersticial, con algunos elementos de fibrosis, con patrón de probable neumonía intersticial usual. Ateromatosis aortocoronaria. Dilatación de la arteria pulmonar. Bocio difuso.